Informe de TC de tórax
Hallazgos: Árbol tráqueo-bronquial principal permeable. Pulmones bien insuflados, sin imágenes de condensación. Granuloma calcificado de 6mm en el segmento basal posterior del lóbulo inferior izquierdo. No se observa derrame pleural. No se observa linfonodos mediastínicos aumentados de tamaño. Grandes vasos mediastínicos de trayecto y calibre normal. Calcificaciones parietales a nivel del arco aórtico, troncos supraaórticos y arterias coronarias. La aorta ascendente no presenta placas calcificadas. Corazón de tamaño normal. Imágenes nodulares hipodensas corticales en ambos riñones.
Impresión: Ateromatosis cálcica aórtica y arterias coronarias. Nodulos corticales renales de naturaleza indeterminada.